Hallazgos:
La aorta ascendente mide 37 mm y la descendente 26 mm de diámetro respectivamente. Ambas arterias carótidas comunes son de calibre normal y se originan de un tronco común, distal a ellas nace la arteria subclavia izquierda que presenta un calibre y trayecto normales. La arteria subclavia derecha nace distal a ésta última y se dirige por la región posterior del esófago hacia la derecha para adoptar su ubicación normal. Su calibre es normal, de 14 mm en el origen. El esofago esta comprimido a este nivel entre la arteria y la traquea. Arterias vertebrales de calibre y trayecto normales. El tronco de la arteria pulmonar mide 29 mm, sin signos de tromboembolismo pulmonar. Árbol traqueo-bronquial principal permeable. Parénquima pulmonar sin condensación ni nódulos. Superficies pleurales y pericardio sin alteraciones. Corazón de tamaño normal. No se observan linfonodos mediastínicos aumentados de tamaño. Esqueleto torácico sin alteraciones. Fracturas costales derechas antiguas.

Impresión:
Arteria subclavia derecha aberrante.